Tomografía computada de tórax
Descripción de hallazgos: Árbol traqueo-bronquial principal permeable. Pulmones sin imágenes de condensación. No hay variaciones en el pequeño nódulo de 3 mm del segmento lingular (imagen 186). No han aparecido nuevos nódulos. Superficies pleurales y pericárdica sin alteraciones. Corazón de tamaño normal. Grandes vasos mediastínicos de trayecto y calibre normales. No se observa linfonodos mediastínicos aumentados de tamaño. Esqueleto torácico sin lesiones traumáticas ni infiltrativas evidentes. Reservorio de quimioterapia pectoral derecho, con catéter cuyo extremo distal se encuentra insinuado en aurícula derecha.
Impresión: Pequeño nódulo pulmonar lingular indeterminado, sin variaciones respecto examen previo.